TC de tórax

Descripción de hallazgos:
Arbol traqueobronquial principal permeable. No se observan focos de condensación ni nódulos. Bandas atelectásicas en lóbulo medio, língula y segmentos basales del lóbulo inferior derecho. No observo derrame pleural ni neumotórax. Corazón de tamaño normal. Aorta de trayecto y calibre habitual. No se observa linfonodos mediastínicos aumentado de tamaño. Remanente de tejido timico en mediastino anterior.

Impresión diagnóstica:
Bandas atelectásicas en lóulo medio, língula y lóbulo inferiro derecho, de aspecto residual.